HALLAZGOS:
Árbol traqueo-bronquial principal permeable. Pulmones adecuadamente insuflados, sin imágenes de condensación ni nódulos sospechosos. Superficies pleurales y pericardio sin alteraciones. No se observa derrame pleural ni neumotórax. Corazón de tamaño normal. Grandes vasos mediastínicos de trayecto y diámetro normales. No se observan linfonodos mediastínicos aumentados de tamaño. Esqueleto torácico sin lesiones traumáticas ni destructivas evidentes Densidad heterogénea de la glándula tiroides que se sugiere evaluar con ecografía.

IMPRESIÓN:
TC de tórax sin hallazgos de significado patológico. Densidad heterogénea de la glándula tiroides que se sugiere evaluar con ecografía.